Informe de TC de tórax
Descripción de hallazgos: Árbol tráqueo-bronquial principal permeable. Acúmulo de secreciones en tráquea y bronquio fuente izquierdo. Persiste leve engrosamiento de paredes bronquiales en lóbulos inferiores. Grandes vasos mediastínicos de trayecto y calibre normal. El tronco de la arteria pulmonar mide 26 mm. Aorta ascendente mide 32 mm y aorta descendente mide 23 mm, con calcificaciones parietales a nivel del arco aortico. Enfisema centrolobulillar y paraseptal moderado que predomina en ambos lóbulos superiores, asociado a bulas apicales derechas, de similares características a examen previo. Persiste nódulo sólido en el segmento basal posterior derecho de 6 mm, visible en examen previo. Bandas atelectasicas basales bilaterales con un tenue halo en vidrio esmerilado. No se observa derrame pleural. No se observa linfonodos mediastínicos aumentados de tamaño. Corazón de tamaño normal. Nódulo de 19 mm. suprarenal derecho y de 18 mm a izquierda hipodensos
Impresión: Enfisema centrolobulillar y paraseptal moderado, asociado a alteración difusa de la vía aérea y atelectasias basales. Nódulo pulmonar de naturaleza indeterminada, sin cambio respecto a examen previo. Nódulos suprarenales bilaterales, compatibles con adenomas.